DESCRIPCIÓN DE HALLAZGOS: Tráquea y bronquios principales permeables. Pulmones sin condensaciones ni nódulos sospechosos. Enfisema centrolobulillar leve. No se observa derrame pleural. Grandes vasos mediastínicos de calibre y trayecto conservado. Placas de ateroma en la pared aórtica. Corazón de tamaño normal. No se aprecia derrame pericárdico. Linfonodos mediastínicos, menores de 10 mm. Esqueletos torácico sin alteraciones infiltrativas ni traumáticas. Protrusiones osteofìticas gruesas en segmentos dorsales y lumbares proximales.
IMPRESIÓN: Examen sin hallazgos sugerentes diseminación en el tórax. Enfisema pulmonar leve. Ateromatosis aórtica y coronaria.